Informe de TC de tórax

Hallazgos:
Tráquea y bronquios principales permeables, pulmones bien insuflados sin masas, nódulos ni compromiso intersticial. Superficies pleurales libres. No hay derrame pleural ni pericárdico. La aorta torácica es de calibre normal, pero presenta acentuada ateromatosis mixta del arco y del segmento descendente, ateromatosis coronaria con placas calcificadas en arteria descendente anterior. Corazón de tamaño normal. No hay adenopatías ni masas mediastínicas. En el arco lateral de la séptima costilla derecha y aspecto anterior del cuerpo vertebral T12 hay focos escleróticos que se correlacionan con focos en cintigrafía reciente. No observo otras lesiones óseas sospechosas.

Impresión:
Lesiones óseas escleróticas sugerentes de implantes secundarios. Ateromatosis aórtica y coronaria.